TC de tórax

Descripción de hallazgos:
Adecuada opacificación de la arteria pulmonar y de sus ramas, sin identificarse defectos de llenado. Tronco pulmonar mide 25 mm. Corazón de tamaño normal, con relación VD/VI conservada. Pericardio fino. Aorta torácica de calibre normal. Tráquea y bronquios principales permeables. Nódulo sólido de 3 mm del segmento anterior del lóbulo superior derecho (imagen 159). No se observan focos de condensación. Superficies pleurales sin alteraciones. No se observan linfonodos mayores de 10 mm. Esqueleto torácico sin lesiones traumáticas ni destructivas.

Impresión diagnóstica:
Sin evidencia de tromboembolismo pulmonar.